Tomografía computada de tórax

Hallazgos:
Bula apical derecha de 13 mm. Árbol tráqueo-bronquial principal permeable. Tubo endotraqueal en adecuada posición. Grandes vasos mediastínicos de trayecto y calibre normal. Aorta ascendente mide 31 mm, aorta descendente 13 mm y arteria pulmonar 20 mm. Vía venosa central en vena cava superior. Focos de condensación en segmentos basales posteriores y opacidades focales parcheadas en vidrio esmerilado en ambos campos pulmonares asociado a nódulos centrolobulillares. Leve derrame pleural bilateral. No se observa linfonodos mediastínicos aumentados de tamaño. Corazón de tamaño normal.

Impresión:
Los hallazgos descritos son compatibles con focos de origen infeccioso. Leve derrame pleural bilateral.